TC de tórax

Hallazgos:
Tráquea y bronquios principales, permeables. Secreciones traqueales escasas. Persiste el leve enfisema paraseptal y centrolobulillar aislado de predominio en lóbulos superiores, sin cambios significativos. Discreto incremento del retículo periférico asociado a vidrio esmerilado bilateral, particularmente más evidente en el aspecto posterolateral de ambos lóbulos inferiores, en língula y en el aspecto anterior de ambos lóbulos superiores. Existe leve respeto subpleural en bases pulmonares. No se observa panalización. No se identifican imágenes de condensación. Persisten los nódulos pulmonares sólidos bilaterales no mayores de 5 mm, sin variación de tamaño. No se han agregado nuevos nódulos. No se observa derrame pleural ni pericárdico. Corazón de tamaño normal. Calcificaciones en vasos coronarios. Aorta de calibre y trayecto normales, con placas de ateroma calcificadas parietales. Calcificaciones en origen de troncos supraaórticos. Tronco de la arteria pulmonar de calibre normal. No se identifican adenopatías mediastínicas. Discreta hernia hiatal por deslizamiento sin cambios. No se identifican lesiones óseas destructivas en esqueleto torácico. Cambios degenerativos de la columna dorsal. Nódulo suprarrenal derecho con densidad menor a 10 UH y lesiones corticales renalessin cambios.

Impresión:
Enfisema pulmonar, asociado a enfermedad pulmonar intersticial difusa inconsistente con UIP, posiblemente relacionada al tabaco y que muestra discreta progresión. Nódulos pulmonares bilaterales indeterminados, estables. Ateromatosis aortocoronaria y de vasos supraaórticos. Resto sin cambios.